Hallazgos:
Vía aérea prinicipal permeable, con escasas secreciones traqueales. Pequeño nodulo poligonal en el segmento apical del LSD de 5 mm. Nódulo sólido pericisural del segmento apicoposterior. Ambos compatible con linfonodo intrapulmonar. Leve enfisema centrolobulillar y paraseptal. No se observan focos de condensación, No se observa derrame pleural ni neumotórax. Superficies pleurales y pericardio sin alteraciones. Corazón de tamaño normal. No se observa derrame pericárdico. Calcificaciones de las arterias coronarias. Grandes vasos mediastínicos de trayecto y calibre normal. Placas de ateroma calcificadas de la aorta ascendente y el arco aórtico. No se observan linfonodos aumentados de tamaño. Esqueleto tóracico sin lesiones traumáticas ni destructivas. Cambios degenerativos de la columna dorsal.

Impresión diagnóstica:
Estudio sin evidencia de diseminación torácica del primario conocido. Enfisema pulmonar. Ateromatosis aortocoronaria.